Informe de TC de tórax
Hallazgos: Árbol traqueo bronquial principal permeable. Bronquio traqueal para el segmento apical del lóbulo superior derecho, como variante anatómica. No se observa imágenes de condensación ni nódulos sospechosos. Mínimo enfisema centrolobulillar sin cambios. Superficies pleurales y pericardio sin alteraciones. No se observa derrame. Corazón de tamaño normal. Grandes vasos mediastínicos de trayecto y calibre normal. Ateromatosis aortocoronaria, con calcificaciones de la raíz aórtica. No se observa linfonodos mediastínicos aumentados de tamaño. No se observan lesiones óseas destructivas en esqueleto torácico.
Impresión: Mínimo enfisema pulmonar. Ateromatosis aortocoronaria.